Hallazgos: Arbol traqueo-bronquial principal permeable. Nódulo en vidrio esmerilado de 6 mm apical derecho (Imagen 36) Corazón de tamaño normal. Pericardio sin alteraciones. Grandes vasos mediastínicos de trayecto y calibre normal. Pequeñas calcificaciones parietales aisladas en aorta y sus ramas coronarias. No se observan linfonodos mediastínicos aumentados de tamaño. No se observa derrame pleural. Múltiples imágenes hipodensas pequeñas en cuerpos vertebrales cervicales y dorsales altos, así como también esternales, sin compromiso cortical, de aspecto indeterminado. Gran lesión hipodensa en lóbulo hepático derecho de 6 cm.
Impresión: Pequeño nódulo pulmonar derecho de naturaleza indeterminada. Pequeñas lesiones óseas hipodensas de columna cervical y dorsal y esternón, no específicas. Lesión focal hepática.